INFORME DE TC DE TÓRAX

DESCRIPCIÓN DE HALLAZGOS:
Árbol tráqueo-bronquial principal permeable. Grandes vasos mediastínicos de trayecto y calibre normal. En el parénquima pulmonar no se observan imágenes de condensación. Nódulos subpleurales de 4 mm en el lóbulo medio, segmento superior del lóbulo inferior izquierdo y en la cisura mayor izquierda. Atelectasia subsegmentaria en el segmento lingular inferior. No se observa derrame pleural. No se observa linfonodos mediastínicos aumentados de tamaño. Corazón de tamaño normal.

IMPRESIÓN DIAGNÓSTICA:
Nódulo pulmonares bilaterales sugerentes de linfonodos intrapulmonares.